Hallazgos:
Neumonía por Covid, DD elevado, descartar tromboembolismo pulmonar versus neumonía. No se cuenta con exámenes previos. Hallazgos. Contraste adecuado de la arteria pulmonar y sus ramas, no se observaron defectos de llenado que sugieran trombos. Tronco arterial pulmonar de calibre normal. Corazón de tamaño normal, no se observa derrame pericárdico, tampoco derrame pleural. Calcificaciones en el anillo mitral. Aorta torácica permeable y de calibre normal, con calcificaciones parietales. Linfonodos hiliares derechos de hasta 10 mm. Vía aérea principal permeable. Bronquiectasias quísticas y varicosas en los lóbulos superiores, mayor a izquierda, así como en el segmento superior del lóbulo inferior izquierdo, se acompañan de algunas calcificaciones y disminución de volumen. Focos de vidrio esmerilado parcheados peribroncovasculares y periféricos bilaterales en todos los lóbulos, de predominio en las bases. Sin lesiones óseas de carácter agresivo. Pequeña hernia hiatal por deslizamiento.

Impresión diagnóstica:
Sin evidencias de tromboembolismo pulmonar. Hallazgos altamente sugerentes de neumonía por Covid 19. Cambios cicatriciales pulmonares en lóbulos superiores y segmento superior del lóbulo inferior izquierdo. Ateromatosis aórtica. Hernia hiatal.